TOMOGRAFÍA COMPUTADA DE TÓRAX

DESCRIPCIÓN DE HALLAZGOS:
Tráquea y bronquios principales permeables. Estructuras vasculares mediastínicas de trayecto y calibre normal. No se observa linfonodos mediastínicos aumentados de tamaño. Cámaras cardíacas de tamaño normal. Pericardio fino. No se observa foco de condensación pulmonar ni nódulos pulmonares sospechosos.

IMPRESIÓN:
Examen sin hallazgos patológicos significativos.